TC de tórax

Hallazgos:
Examen técnicamente adecuado, con buena opacificación de la arteria pulmonar y sus ramas. Se identifican defectos de llene compatibles con trombos de ramas de la arteria pulmonar para segmentos anterior, posterior y apical del LSD. Se observan otras imágenes similares en ramas para el segmento posterior del LID y segmento lateral del LII. Tronco de la arteria pulmonar de 29 mm de diámetro. Cámaras cardiacas de tamaño conservado, con relación VD/VI < 1. Calcificación del anillo valvular mitral. Grandes vasos mediastínicos sin alteraciones. No se observan linfonodos mediastínicos aumentados de tamaño. Superficies pleurales y pericardio sin alteraciones. Árbol traqueo-bronquial principal permeable. Campos pulmonares sin imágenes de condensación ni nódulos sospechosos. Bandas atelectasicas bibasales, en lóbulo medio y lingula. Espondilosis dorsal con acuñamiento del cuerpo vertebral de T12. Resto del esqueleto torácico sin lesiones traumáticas ni infiltrativas evidentes. Placas de ateroma calcificadas aorticas, en troncos supra aorticos y coronarias. Marcapaso con electrodos en aurícula y ventrículo derechos. En porciones visibles del abdomen se identifica un cálculo en la vesícula de 24 mm.

Impresión diagnóstica:
Signos de tromboembolismo pulmonar bilateral segmentario, sin signos de sobrecarga derecha. Ateromatosis cálcica aortica, troncos supra-aorticos y coronaria. Colelitiasis como hallazgo incidental.